Descripción de hallazgos:
Árbol traqueobronquial principal permeable. Pequeño nódulo calcificado yuxtadiafragmatico en el segmento basal anterior del lobulo inferior derecho, sin cambios. Pequeña densidad lineal en el seno costofrénico derecho, que no ha variado significativamente respecto a control previo. Corazón y grandes vasos mediastínicos sin alteraciones. No hay evidencias de adenopatías mediastínicas. Reservorio de quimioterapia subcutáneo . El cateter se ha fracturado a nivel de su entrada a la vena subclavia, con migración del segmento distal a la arteria pulmonar izquierda y ramas subsegmentaria basal posterior del lobulo inferior izquierdo. En el parénquima pulmonar distal a este se observa una zona de atenuación en vidrio esmerilado que puede corresponder a hemorragia alveolar secundaria a la circulación pulmonar.

Impresión:
Examen sin evidencias de extensión intratorácica de su enfermedad de base. Pequeño granuloma calcificado del lobulo inferior derecho sin variaciones. Fractura del cateter de quimioterapia con migración del segmento distal a arteria pulmonar.